Tomografía computada de tórax
Descripción de hallazgos: Árbol tráqueo-bronquial principal permeable. Grandes vasos mediastínicos de trayecto y calibre normal, ateromatosis cálcica aórtica. Catéter venoso central subclavio izquierdo con extremo distal en vena cava superior. Pulmones bien insuflados, sin imágenes de condensación. Nódulos pulmonares espiculados (la mayoría con calcificación central) persisten sin cambios en comparación con estudio previo (imágenes 78, 85, 88, 130, 203). En particular, la lesión del segmento basal anterior del lóbulo inferior derecho no ha aumentado de tamaño, mide aproximadamente 7 mm (media 33 mm en primer examen del 24.10.2011). Nódulo en vidrio esmerilado de 6mm (imagen 151) sin cambios. No se observa derrame pleural. No se observa linfonodos mediastínicos ni hiliares aumentados de tamaño. Corazón de tamaño normal. Engrosamiento tercio medio esofágico sin cambios con respecto a estudio anterior.
Impresión diagnóstica: Nódulos pulmonares sin cambios en comparación con estudios previos. Lesión mural sólida esofágica estable.